Informe de TC de tórax
Hallazgos: Árbol traqueo-bronquial principal permeable. Numerosos nódulos pulmonares bilaterales con patrón de calcificación benigna de hasta 3 mm. No se observa focos de condensación ni nódulos de aspecto sospechoso. Bandas atelectásicas en ambos lóbulos inferiores. Pericardio fino, sin derrame. No se aprecia derrame pleural. Corazón de tamaño normal. Grandes vasos mediastínicos permeables y de calibre conservado. No identifico linfonodos mediastínicos mayores a 10 mm. Pequeños linfonodos epipericárdicos de 3 mm, inespecíficos. Esqueleto torácico sin lesiones infiltrativas evidentes.
Impresión diagnóstica: Estudio sin evidencia de diseminación de primario conocido. Linfonodos epipericárdicos, inespecíficos.